Tomografía computada de tórax

Hallazgos:
Árbol tráqueo-bronquial principal permeable. Escasas bronquiolectasias cilíndricas en las bases. Grandes vasos mediastínicos de trayecto y calibre normal. Placas ateromatosas cálcicas en la aorta y coronarias. Pulmones sin imágenes de condensación. Nódulo pulmonar sólido de 5 mm en el segmento superior del lóbulo inferior derecho (imagen 157). Nódulo calcificado anterior subpleural en el lóbulo medio, benigno. Atelectasia en banda del lóbulo superior derecho de aspecto cicatricial. Finas bandas atelectásicas basales y en la língula. Quiste aéreo subpleural basal posterior izquierdo de 10 mm, inespecífico. No se observa derrame pleural. No se observa linfonodos mediastínicos ni axilares mayores de 10 mm. Linfonodos hiliares derechos de 8 mm. Varios linfonodos del mediastino están densamente calcificados. Corazón de tamaño normal. No hay derrame pericárdico. Esqueleto torácico sin lesiones infiltrativas ni traumáticas. Tiroides de tamaño conservado, nódulos hipodensos bilaterales, el mayor de 15 mm en el lóbulo izquierdo.

Impresión:
Linfonodos hiliares derechos levemente aumentados de tamaño, inespecíficos. Bronquiolectasias basales escasas. Pequeño nódulo pulmonar del lóbulo inferior derecho, de naturaleza indeterminada. Ateromatosis cálcica aorto-coronaria. Nódulos tiroideos.